Hallazgos:
Tráquea y bronquios principales permeables. Engrosamiento bronquial leve, de predominio hacia segmentos basales del lóbulo inferior derecho. No se observan imágenes de condensación. Disminución de volumen del campo pulmonar derecho. Campo pulmonar izquierdo adecuadamente insuflado. No se observan imágenes de condensación. Persisten las opacidades reticulares interlobulillares subpleurales de predominio periférico bilateral, con mayor compromiso bibasal, asociando leve vidrio esmerilado y presencia de algunas bronquiectasias por tracción. No se observa panalización. Numerosos nódulos pulmonares bilaterales, algunos de ellos calcificados parcialmente, sin cambios significativos de tamaño. Los de mayor tamaño en el segmento superior del lóbulo inferior derecho de 7 mm y 5 mm (imagen 178 e imagen 152 respectivamente), basal subpleural derecho de 7 mm (imagen 229) y de 6 mm segmento anterior del lóbulo superior izquierdo (imagen 151). Numerosas calcificaciones parenquimatosas bibasales predominantemente a derecha. Engrosamiento pleural derecho prácticamente circunferencial, que compromete predominantemente la pleura parietal y superficie diafragmática anterolateral, identificando algunas áreas de engrosamiento nodular e irregular que realzan y alcanzan un grosor de hasta 22 mm (imagen 213 en ventana mediastino). Se asocia a leve derrame pleural en porciones declives del hemitórax derecho. Superficie pleural izquierda, sin alteraciones significativas ni derrame pleural. Grandes vasos mediastínicos de calibre y trayecto normales. Placas ateromatosas hipodensas, algunas calcificadas en arco aórtico, aorta descendente y en ambas arterias subclavias. Corazón de tamaño normal. Calcificaciones en vasos coronarios. Adenopatías mediastínicas en espacio prevascular y epipericárdicas derechas, estas últimas adyacentes al engrosamiento pleural y que también impresionan contactar la superficie pericárdica. No se observa derrame ni engrosamiento pericárdico categórico. También se identifican adenopatías hiliares derechas de hasta 10 mm, con algunas calcificaciones. Esqueleto torácico sin lesiones de aspecto agresivo.

Impresión diagnóstica:
Engrosamiento pleural derecho y leve derrame, que dado el antecedente puede corresponder a un compromiso secundario a exposición al asbesto. No es posible descartar un mesotelioma. Se sugiere considerar estudio histológico. Signos de enfermedad pulmonar intersticial difusa con elementos de fibrosis, posiblemente en contexto de exposición a asbesto. Nódulos pulmonares bilaterales, de aspecto indeterminado. Ateromatosis aortocoronaria y de vasos supra-aórticos.